Hallazgos:
Examen técnicamente limitado por artefacto de movimiento respiratorio hacia las bases lo que dificulta la valoración de las ramas pulmonares. Adecuada opacificación de la arteria pulmonar y sus ramas. No se observan defectos de llene en el árbol arterial pulmonar sugerente de trombos. Cámaras cardíacas de tamaño aumentado, a expensas de cavidades izquierdas, con relación VD/ VI menor a 1. Se observa adelgazamiento de la pared anterior, septal y nivel del ápex con área de infiltración grasa, sugerente de infarto antiguo. Desfibrilador implantado en la pared torácica superior izquierda con coils a nivel vena cava superior y ventrículo derecho. Electrodo en orejuela derecha. El tronco de la arteria pulmonar mide 25 mm. Aorta torácica de trayecto y calibre normales. No se observa linfonodos mediastínicos aumentados de tamaño. Superficies pleurales y pericardio sin alteraciones. Árbol traqueo bronquial principal permeable. No se observan focos de condensación. Engrosamiento septal liso en los lóbulos inferiores. Esqueleto torácico sin lesiones traumáticas ni destructivas.

Impresión diagnóstica:
Examen sin evidencias de tromboembolismo pulmonar. Signos de edema pulmonar. Cardiomegalia. Infarto antiguo anteroseptoapical.